Tomografía computada de tórax
Descripción de hallazgos: Derrame pleural bilateral, de moderada cuantía. Condensación parcial de los lóbulos inferiores, posiblemente por atelectasia pasiva secundaria a los derrames pleurales. Las extensas imágenes de ocupación del espacio aéreo que comprometían ambos campos pulmonares en examen previo han desaparecido persistiendo sólo algunas imágenes residuales de atenuación en vidrio esmerilado en el lóbulo superior izquierdo. Persiste una imagen redondeada espontáneamente densa en mediastino anterior, compatible con un hematoma ,sin cambios significativos.